TC de tórax
Descripción de hallazgos: Examen limitado por artefacto de movimiento. Arteria pulmonar y sus ramas lobares permeables, de calibre y trayecto conservados, sin imágenes intraluminales sugerentes de trombos. Defecto de llene con falta de opacificación de contraste en ramas segmentarias basales derechas. Aorta de trayecto y calibre normales Cavidades cardíacas de características habituales. Tráquea y bronquios principales permeables. Múltiples adenopatias paraaotica izquierda, paratraqueales derechas e izquierdas e hiliares izquierda. Masa pulmonar que compromete língula y segmento basal anteromedial izquierdo, que mide 5.8 cms de diámetro mayor, que produce oclusión distal del bronquio lingular y segmentario. Nódulos subpleurales cisurales adyacentes. Leve derrame pleural bilateral, de predominio a izquierda. Hernia hiatal.
Impresión: Masa pulmonar izquierda de aspecto neoplásico, con compromiso del bronquio lingular y adenopatias mediastínicas bilaterales. Derrame pleural bilateral. Signos de trombosis segmentaria en ramas basales derechas. Hernia hiatal.